TC de tórax
Hallazgos: Árbol traqueo-bronquial principal permeable. Divertículo traqueal posterolateral derecho sin cambios. No se observa imágenes de condensación. Tenue nódulo subsólido de 3 mm en el segmento apical de LSD (imagen 103), sin cambios. Opacidad de aspecto nodular de 5 mm en el segmento medial del LM (imagen 152), sin variaciones. No se observa aparición de nuevos nódulos. Cambios fibróticos focales en relación a osteofitos de cuerpos vertebrales medios. Bandas atelectásicas basal derecha y lingular ya presentes previamente, sin cambios. Superficies pleurales y pericardio sin alteraciones. Corazón de tamaño normal. Grandes vasos mediastínicos de calibre y trayecto normales. Ateromatosis cálcica de la aorta. No se observa linfonodos mediastínicos mayores de 10 mm. Esqueleto torácico sin lesiones traumáticas ni destructivas. Cambios degenerativos de columna dorsal.. Tiroides de tamaño conservado, con pequeños nódulos hipodensos bilaterales, sin cambios. Reservorio de quimioterapia en pared torácica anterior izquierda con extremo distal de catéter en vena cava superior, sin cambios de posición.
Impresión: Nódulo pulmonar derecho de pequeño tamaño, estable. Ateromatosis cálcica de la aorta. Nódulos tiroideos hipodensos.